Descripción de hallazgos:
Árbol traqueo-bronquial principal permeable. Persiste la banda atelectásica basal posterior izquierda LII. Nódulos pulmonares bilaterales menores de 4 mm, sin cambios significativos en cuanto su tamaño. No se identifican nuevos nódulos sospechosos. Superficies pleurales y pericardio sin alteraciones. Corazón de tamaño normal. Grandes vasos mediastínicos de trayecto y calibre normales. Ateromatosis de aorta descendente. No se aprecia linfonodos mediastínicos aumentados de tamaño. No se observa lesiones óseas destructivas o infiltrativas. Cambios degenerativos de la columna vertebral.

Impresión:
Estabilidad de los pequeños nódulos pulmonares bilaterales, de aspecto inespecífico. Ateromatosis aórtica.